Informe de TC de tórax
Antecedentes clínicos: Mieloma múltiple, masa pelviana izquierda con hidroureteronefrosis secundaria. Se cuenta con examen de diciembre de 2018 para comparar.
Descripción de hallazgos: Vía aérea principal permeable. Enfisema paraseptal sustancial. Leves signos de bronquiolitis respiratoria, en relación con tabaco. No se observa condensaciones ni nódulos pulmonares de carácter sospechoso. No se observa derrame pleural ni pericárdico. Grandes vasos mediastínicos permeables y de calibre normal. Para ateroma hipodensa en el segmento proximal de la arteria subclavia izquierda, descrita previamente, con estenosis mayor del 50%. Corazón de tamaño normal. No se observa adenopatías mediastínicas. Leve aumento de tamaño de la masa intercostal derecha con extensión al tejido adiposo extrapleural y a la pared torácica, , mide 37 mm y medía 34 mm. La otra lesión más pequeña del tejido adiposo extrapleural del tercer espacio intercostal derecho ha aumentado de 9 a 10 mm. No se observa lesiones óseas de aspecto agresivo. Leve disminución de altura de algunos cuerpos vertebrales dorsales medios. Ginecomastia.
Impresión: Leve aumento de tamaño de las lesiones de partes blandas intercostales derechas. Resto del examen sin variaciones significativas.